DESCRIPCIÓN DE HALLAZGOS:
Examen técnicamente limitado por artefacto de movimiento respiratorio y cardiaco. Se logró adecuada opacificación de la arteria pulmonar y sus ramas. No se observan defectos de llene en el árbol arterial pulmonar compatibles con trombos. Tronco de la arteria pulmonar de 32 mm de diámetro, asociado a dilatación de sus ramas parenquimatosas, más evidente a izquierda. Cámaras cardiacas de tamaño conservado, con relación VD/VI < 1. Aorta de calibre normal. Linfonodos paratraqueales inferiores izquierdos de hasta 10 mm en su eje menor. Superficies pleurales y pericardio sin alteraciones. Derrame pleural izquierdo tabicado, con atelectasia pasiva del LII. Árbol traqueo-bronquial principal permeable, de paredes engrosadas. Traqueoceles posterolaterales derechos. Bronquiectasias y bronquiolectasias derechas, con algunas impactaciones mucosas distales. Cambios postquirúrgicos de lobectomía superior derecha. Espacio residual post neumonectomía apical derecho. Pequeños focos de condensación peribroncovasculares a derecha y nódulos centrolobulillares, posiblemente en contexto inflamatorio-infeccioso. Atelectasias subsegmentarias bibasales y en LM. Quistes pulmonares simples bilaterales. Esqueleto torácico sin lesiones traumáticas ni infiltrativas evidentes. Resección costal parcial de las costillas 6 y 7 derechas.

IMPRESIÓN:
Examen sin evidencias de tromboembolismo pulmonar. Leve dilatación del tronco de la arteria pulmonar, asociado a patrón en vidrio esmerilado, que puede estar en contexto de hipertensión arterial pulmonar. Pequeños focos de condensación peribroncovasculares a derecha y nódulos centrolobulillares, posiblemente en contexto inflamatorio-infeccioso. Derrame pleural izquierdo tabicado, con atelectasia pasiva del LII. Atelectasias subsegmentarias bibasales y en LM. Bronquiectasias y bronquiolectasias derechas.